Informe de TC de tórax
Hallazgos: Árbol tráqueo bronquial principal permeable. No se observa imágenes de condensación ni nódulos de carácter sospechoso. Superficies pleurales y pericardio sin alteraciones. Corazón de tamaño normal. Extensas calcificaciones en vasos coronarios. Stent en la CD. Grandes vasos mediastínicos de trayecto y calibre normales. Algunas calcificaciones en la pared aórtica del cayado. En la aorta ascendente no se observan placas de calcio. Pequeña imagen nodular en mediastino anterior con densidad líquida que puede corresponder un quiste o divertículo pericárdico. No se observa linfonodos mediastínicos de tamaño aumentado. Esqueleto torácico sin lesiones destructivas evidentes. Aumento de tamaño del lóbulo tiroideo derecho . Quiste hepático.
Impresión diagnóstica: Extensa ateromatosis coronaria.